Tomografía computada de tórax
Descripción de hallazgos: Medidas de la aorta: Segmento Medida (mm) Anillo valvular aórtico 30 Porción sinusal 36 Unión sino-tubular 37 Aorta ascendente proximal 46 (máxima dilatación) Aorta ascendente distal 36 Arco aórtico 31 Istmo 24 Aorta descendente 28 Aorta infradiafragmática 25 Tronco de la arteria pulmonar normal, mide 27 mm de diámetro. Leve cardiomegalia, con aumento del diámetro intraluminal del ventrículo izquierdo y leve engrosamiento parietal. Engrosamiento y calcificación valvular aórtica. Superficie pleural y pericardio sin alteraciones. No se observan linfonodos aumentados de tamaño en el mediastino. No se observan calcificaciones parietales aórticas. Árbol tráqueo-bronquial principal permeable. No se observan imágenes de condensación. Nódulo sólido de 5 mm en el segmento ápico-posterior del LSI. Nódulo poligonal en el segmento medial del LM de 4 mm. Tenue patrón de opacidades reticulares basales, dada por hipoinsuflación. Pequeño hemangioma en el cuerpo vertebral T10. No se observan otras lesiones destructivas en el esqueleto torácico.
Impresión: Valvulopatía aórtica Aneurisma de aorta ascendente. Nódulo pulmonar del LSI de naturaleza indeterminada.